Informe de TC de tórax
Hallazgos: Vía aérea central permeable. Parénquima pulmonar parcialmente insuflado, presenta tenues opacidades mal delimitada en vidrio esmerilado la base izquierda de aspecto inflamatorio. Escasas opacidades lineales bibasales. Pequeño foco de fibrosis posicional adyacente a osteofitos en lóbulo inferior derecho. Corazón y vasos mediastínicos de calibre normal, calcificación severa de arterias coronarias. No hay adenopatías hiliares ni mediastínicas. No hay derrame pleural ni pericárdico.
Impresión: Ateromatosis cálcica de arterias coronarias. Tenues focos de aspecto inflamatorio en base izquierda.